Informe de TC de tórax
Descripción de hallazgos: Árbol tráqueo-bronquial principal permeable. Múltiples nódulos sólidos de distribución al azar en todos los lóbulos pulmonares, el mayor de 10 mm ubicado en el segmento basal lateral del lóbulo inferior derecho. No se observan imágenes de condensación. Superficies pleurales y pericardio sin alteraciones. Grandes vasos mediastínicos de morfología y calibre normales. Corazón de tamaño aumentado, disminución de la densidad de la sangre con respecto a la pared del VI, compatible con anemia. No se observan linfonodos mediastínicos aumentados de tamaño. Esqueleto torácico sin evidencias de lesiones traumáticas o infiltrativas evidentes. Incidentalmente, se observa hidronefrosis bilateral.
Impresión: Múltiples nódulos pulmonares de aspecto indeterminado, en el contexto podrían corresponder a implantes.